Informe de TC de tórax

Descripción de hallazgos:
Tráquea y bronquios principales permeables. Pulmones bien insuflados. No se observan focos de condensación. Densidades lineales de aspecto residual en el lóbulo superior derecho. No se observan nódulos pulmonares sospechosos mayores de 4 mm. Pleuras y pericardio impresionan normales. Corazón de tamaño normal. Aorta de calibre normal. Placas de ateroma calcificadas en aorta y vasos supra aórticos. Dilatación del tronco de la arteria pulmonar. Linfonodos mediastínicos e hiliares de tamaño y aspecto normal. Esqueleto torácico sin lesiones infiltrativas ni traumáticas evidentes.

Impresión:
Lesiones de aspecto residual en el LSD Dilatación del tronco de la arteria pulmonar lo que puede traducir hipertensión pulmonar.